Hallazgos: Se compara con tomografia computada previa del 14.07.09. Tráquea y bronquios principales permeables. Nódulo de 4 mm en el segmento lateral del lobulo medio. Nódulo de 3 mm en el segmento basal anterior del lobulo inferior derecho. Nódulo de 4 mm en el segmento lingular inferior. No presentan variaciones de tamaño con respecto a tomografia previa. Finas bandas atelectásicas bibasales. Grandes vasos de configuración y calibre normal. No se observan linfonodos hiliares ni mediastínicos aumentados de tamaño. Corazón de tamaño normal. Se observa hernia hiatal por desplazamiento.
Impresión diagnóstica: Pequeños nódulos pulmonares de carácter indeterminado, estables en tamaño